TOMOGRAFÍA COMPUTADA DE TÓRAX

HALLAZGOS:
Examen muy limitado por adquisición en espiración. Tráquea y bronquios fuentes permeables. Extensas adenopatías supraclaviculares, axilares, mediastínicas bilaterales, de la cadena mamaria interna izquierda e hiliares derechas, varias dispuestas en conglomerado, que han aumentado significativamente de tamaño respecto a estudios previos, especialmente en el hilio derecho, condicionando obstrucción del bronquio para el lóbulo medio y severa disminución de calibre de los bronquios para el lóbulo inferior, Persisten los signos de enfermedad pulmonar difusa con algunos elementos de fibrosis sin variaciones significativas. Nódulo pulmonar sólido en el segmento basal anterior del lóbulo inferior derecho de mayor tamaño que en estudio previo, actualmente mide 15 mm (previamente medía 12 mm). Atelectasia parcial del lóbulo medio. Derrame pleural laminar derecho y pequeños focos de engrosamiento pleural basales bilaterales. Materia de sutura periférico en el pulmón derecho. Aorta de calibre conservado, con extensas placas de ateroma calcificadas parietales aórticas y en troncos supraaórticos. Tronco de la arteria pulmonar mide 30 mm. Aumento del compromiso lítico esternal, con extenso componente de partes blandas invadiendo la pared torácica anterior. Fracturas costales bilaterales de aspecto antiguo.

IMPRESIÓN:
Lesión pulmonar nodular, adenopatías múltiples y lesion litica esternal en progresión. Obstrucción del bronquio para el lóbulo medio por adenopatías hiliares con atelectasia distal.